TOMOGRAFÍA COMPUTADA DE TÓRAX
HALLAZGOS: Pulmones hipoinsuflados. Tráquea y bronquios principales permeables. Moderado enfisema pulmonar centrolobulillar de predominio en los lóbulos superiores y leve enfisema paraseptal de predominio en el lóbulo superior izquierdo. Nódulos sólidos subpleurales de aspecto metastasico en el lóbulo superior derecho de 19 x 23 mm y otro nódulo sólido de 6 mm. Nódulo basal derecho de 12 mm. Atelectasias subsegmentarias bibasales. Leve derrame pleural derecho. Corazón de tamaño aumentado. No se observa derrame pericárdico. Grandes vasos mediastínicos de calibre normal. Ateromatosis calcificada aórtica, coronaria y vasos supraaórticos. No se observan linfonodos mediastínicos mayores 10 mm. Cambios degenerativos de la columna dorsal.
IMPRESIÓN: Nódulos sólidos derechos probablemente metastasicos. Moderado enfisema pulmonar. Atelectasias subsegmentarias bibasales. Leve derrame pleural derecho. Ateromatosis calcificada aórtica, coronaria y vasos supraaórticos.